Tomografía computada de tórax

Descripción de hallazgos:
Tráquea y bronquios principales permeables. No se observan focos de condensación. No han aparecido nódulos de aspecto sospechoso. Superficies pleurales sin alteraciones. Corazón de tamaño normal, no se identifica derrame pericárdico. Grandes vasos mediastínicos de trayecto y calibre normales. No han aparecido linfonodos mediastínicos mayores a 10 mm. Disminución de tamaño del nódulo tiroideo izquierdo hipodenso, actualmente mide 8 mm (antes 14 mm). Cambios postquirúrgicos en T11, sin variación. No han aparecido lesiones óseas de aspecto agresivo.

Impresión diagnóstica:
Examen sin evidencia de diseminación torácica de primario conocido. Disminución de tamaño del nódulo tiroideo izquierdo.